INFORME DE TC DE TÓRAX

HALLAZGOS:
Se obtiene adecuado contraste de la arteria pulmonar la cual presenta un diámetro de 31 cm previo a su bifurcación. Adecuado contraste de sus ramas principales y segmentarias, sin identificarse defecto de llene sugerente de tromboembolismo pulmonar. Corazón aumentado de tamaño, a expensas principalmente de sus cámaras derechas. No se observa derrame pericárdico. Aorta ascendente levemente aumentada de diámetro. Aorta descendente sin alteraciones. No se identifican linfonodos mediastínicos aumentados de tamaño. Esófago con sonda enteral en su interior. Árbol traqueobronquial principal permeable. Severo derrame pleural bilateral mayor a derecha, asociado a atelectasias pasivas de los segmentos basales de los lóbulos inferiores. Quiste de 18 mm ubicado en el segmento anterior del lóbulo superior derecho. Disminución de amplitud de los espacios discales D6-D7 y D8-D9 con lesiones liticas en las plataformas adyacentes.

IMPRESIÓN DIAGNÓSTICA:
Examen negativo para TEP. Extenso derrame pleural bilateral asociado a atelectasias pasivas bibasales. Cardiomegalia a expensas de las cámaras derechas. Lesiones líticas a nivel D6-D7 y D8-D9, que en asociación a estudio histológico corresponden a espondilodiscitis.